TC DE TÓRAX

DESCRIPCIÓN DE HALLAZGOS:
Presencia de artefactos de movimiento, lo que limita técnicamente el examen. Se logra adecuado contraste a nivel de arteria pulmonar y ramas segmentarias, las que muestran una morfología elongada. Dudoso defecto de llene en la bifurcación de la rama arterial para el segmento basal posterior del lóbulo inferior derecho. No se observan otros defectos de llene sugerentes de trombos. Arteria pulmonar a nivel de la bifurcación mide 30 mm. Resto de grandes vasos mediastínicos de calibre normal. Ateromatosis cálcica de la aorta y vasos arteriales supraaórticos. Cámaras cardiacas de tamaño aumentado a expensas de un mayor volumen de la aurícula derecha, sin desviación de septo y con relación VD/VI menor a 1. Calcificaciones de arterias coronarias. Derrame pleural bilateral, de leve cuantía a izquierda y moderada cuantía a derecha, de baja densidad. Atelectasia de segmentos basales posterior y lateral del lóbulo inferior derecho. Árbol tráqueo-bronquial principal permeable. Pulmones poco insuflados. Enfisema paraseptal y centrolobulillar. Nódulo sólido de 4 mm en el segmento anterior del lóbulo superior izquierdo. Tenue aumento de la densidad del parénquima pulmonar derecho. No se observa linfonodos mediastínicos aumentados de tamaño. Linfonodo hiliar derecho mide 11 mm en su eje menor.

IMPRESIÓN:
Sin evidencias de Tromeboembolismo pulmonar a nivel de rama segmentaria. Dudosa imagen a nivel subsegmentario en segmento basal posterior del lóbulo inferior derecho. Algunos signos sugerentes de hipertensión pulmonar. Derrame pleural bilateral, de leve cuantía a izquierda y moderada a derecha. Extenso enfisema pulmonar. Ateromatosis cálcica de aorta, vasos supraaórticos y arterias coronarias. Linfonodo hiliar derecho aumentado de tamaño. Pequeño nódulo sólido del lóbulo superior izquierdo de naturaleza indeterminada. Examen técnicamente limitado.